Informe de TC de tórax
Descripción de hallazgos: Tráquea y bronquios principales permeables. Discontinuidad del hemidiafragma izquierdo hacia su aspecto anterior con un defecto herniario de aproximadamente 50 x 52 mm en su diámetros máximos y a través del cual ascienden parte del estómago con rotación gástrica mesenterico-axial y segmentos del colon. Se asocia leve aumento de atenuación del tejido adiposo adyacente a las asas colónicas ascendidas al tórax. Se observa además leve derrame pleural izquierdo, desplazamiento contralateral del mediastino y atelectasia de gran parte del pulmón izquierdo, permaneciendo insuflado sólo la región apical del lóbulo superior izquierdo y el aspecto medial de la língula. Campo pulmonar derecho, adecuadamente insuflado, sin focos de condensación ni nódulos sospechosos. Corazón de tamaño normal. Pericardio fino, sin derrame. Grandes vasos mediastínicos de calibre conservado. No se observan adenopatías mediastínicas. Esqueleto torácico sin lesiones traumáticas ni infiltrativas evidentes.
Impresión: Gran hernia diafragmática izquierda, con discretos cambios edematosos del tejido adiposo peri colónico. Atelectasia de gran parte del pulmón izquierdo y leve derrame pleural asociados a la hernia diafragmática.